HALLAZGOS: Árbol tráqueo-bronquial principal permeable. Como variante anatómica, existe arteria subclavia derecha aberrante. Persisten múltiples nódulos pulmonares bilaterales, algunos de ellos cavitados, que no han variado en número. Los dos nódulos de mayor tamaño del lóbulo inferior derecho han disminuido su diámetro desde 18 a 15 mm y de 19 a 15 mm respecto a estudio previo. No se observa derrame pleural ni neumotórax. No se observa linfonodos mediastínicos aumentados de tamaño. Corazón de tamaño normal. Imagen esclerótica de 8 mm en el cuerpo vertebral T7, inespecífica, presente en examen previo, sin variaciones.
IMPRESIÓN: Nódulo pulmonares bilaterales compatibles con implantes secundarios, sin variaciones en numero, con estabilidad de la mayoría de las lesiones y reducción de tamaño de las dos de mayor tamaño.